TC de tórax

Hallazgos:
Árbol tráqueo bronquial principal permeable. No se observa focos de condensación ni nódulos pulmonares sospechosos. Granuloma calcificado de 3 mm en el segmento apical posterior del lóbulo superior izquierdo, sin cambios. Calcificaciones lineales pleurales apicales, de naturaleza indeterminada, sin cambios. No se identifica derrame pleural ni pericárdico. Corazón de tamaño normal. Grandes vasos mediastínicos de calibre conservado. Vena cava superior izquierda persistente, drenando en seno coronario. No se identifica la vena braquiocefálica izquierda. Leve dilatación de arterias bronquiales desde aorta descendente proximal al hilio pulmonar derecho. Linfonodos mediastínicos de tamaño conservado. Persiste imagen esclerótica del borde posteroinferior del platillo vertebral T11, sin cambios. No se identifican lesiones óseas traumáticas ni destructivas evidentes. Anastomosis esófago yeyunal amplia, sin masas.

Impresión:
Examen sin evidencia de diseminación intratorácica de primario conocido. Vena cava superior izquierda persistente.